Descripción de hallazgos: Tráquea y bronquios de calibre normal, permeables. No se han agregado lesiones nodulares pulmonares ni áreas de condensación. Área focal lobulillar de vidrio esmerilado en el segmento basal anteromedial del lóbulo inferior izquierdo que no estaba presente previamente. Nódulo calcificado de 2 mm en lóbulo superior izquierdo, benigno. No hay evidencias de derrame pleural. Corazón de tamaño y configuración normales. Arteria pulmonar de calibre conservado. Aorta de calibre y trayecto normales. No se han agregado adenopatías en mediastino ni retrocrurales. No se han agregado lesiones óseas. Lesión lítica no agresiva en quinto arco costal derecho.
Impresión diagnóstica: Examen sin evidencias de diseminación al tórax. Foco de vidrio esmerilado del lóbulo inferior izquierdo, que puede ser de origen inflamatorio.